TC de tórax

Descripción de hallazgos:
Árbol traqueo-bronquial principal permeable, con algunas secreciones en la tráquea y bronquio fuente derecho. Atelectasia parcial de los lóbulos superiores, mayor a derecha, con engrosamiento pleural, bandas parenquimatosas retráctiles, calcificaciones y algunas bronquiectasias, de aspecto secuelar. Otras pequeñas opacidades menores de 10 mm en la superficie pleural, con discreta retracción del parénquima adyacente en el segmento lateral del lóbulo medio y segmento superior del lóbulo inferior derecho. Moderada cantidad de enfisema pulmonar de predominio centrolobulillar, con algunas bulas bilaterales, mayores a izquierda de hasta 46 mm. Opacidad nodular focal periférica de 9 mm en el segmento anterior de lóbulo superior izquierdo (imagen 45). Pequeños nódulos pulmonares menores de 4 mm, algunos calcificados. No se observa imágenes de condensación. No se observa derrame pleural. Pequeña placa pleural calcificada en el segmento basal posterior del lóbulo inferior derecho. Corazón de tamaño normal. Calcificaciones coronarias y en el plano valvular aórtico. No se observa derrame pericárdico. Grandes vasos mediastínicos de trayecto y calibre normales. Ateromatosis aortica. Linfonodos retrocrurales derechos y en cadena mamaria izquierda de hasta 9 mm y linfonodo paracardíaco izquierdo de 7 mm. Linfonodo calcificado hiliar derecho. Esófago con contenido líquido en su lumen. Esqueleto torácico sin lesiones traumáticas ni infiltrativas evidentes.

Impresión:
Adenopatías retrocrurales derechas, de la cadena mamaria izquierda y paracardíaca izquierda. Cambios cicatriciales pulmonares bilaterales, posiblemente de origen secuelar tuberculoso. Moderado enfisema pulmonar. Ateromatosis aortica y coronaria.